TOMOGRAFÍA COMPUTADA DE TÓRAX

HALLAZGOS:
Examen técnicamente adecuado, con buena opacificación de la arteria pulmonar y sus ramas. Defectos de llene de ramas subsegmentarias de la arteria pulmonar para el segmento superior del lóbulo inferior izquierdo, sugerente de trombo. Tronco de la arteria pulmonar de 21 mm de diámetro. Cámaras cardiacas de tamaño conservado, con relación VD/VI < 1. Grandes vasos mediastínicos sin alteraciones. No se observan linfonodos mediastínicos aumentados de tamaño. Superficies pleurales y pericardio sin alteraciones. Árbol traqueo-bronquial principal permeable. Opacidad nodular en vidrio esmerilado en el segmento anterior del LSD, que contacta la pleura, de 10 mm. Esqueleto torácico sin lesiones traumáticas ni infiltrativas evidentes.

IMPRESIÓN:
Signos sugerentes de tromboembolismo pulmonar en ramas arteriales subsegementarias en el segmento superior del lóbulo inferior izquierdo. Nódulo pulmonar derecho en vidrio esmerilado. Controlar.